TC DE TÓRAX

HALLAZGOS:
Árbol tráqueo-bronquial principal permeable. Aorta toracica y vasos supraaorticos permeables, de calibre conservado. Nose observa placas ateromatosas ni flan de diseccion. Arterias bronquiales, toracicas internas de pequeño caillbre sin alteraciones evidentes. No se observa alteraciones vasculares de ramas de aorta abdominal evidentes. Pulmones bien insuflados, sin sombras de condensación ni nódulos. Pequeña banda atelectasica en lóbulo medio. No se observa derrame pleural. No se observa linfonodos mediastínicos aumentados de tamaño. Corazón de tamaño normal.

IMPRESIÓN:
Examen sin hallazgos patológicos.